INFORME DE TC DE TÓRAX
HALLAZGOS: Examen técnicamente adecuado, con buena opacificación de la arteria pulmonar y sus ramas. Se observa múltiples defectos de llene en el árbol arterial pulmonar compatibles con trombos lobares, segmentarios y subsegmentarios a derecha e izquierda. Tronco de la arteria pulmonar de 28 mm de diámetro. Signos de sobrecarga derecha con relación VD - VI mayor de 1. Cámaras cardiacas: - Aurícula derecha de 41 mm de diámetro - Ventrículo derecho de 48.6 mm de diámetro - Ventrículo izquierdo de 33.9 mm de diámetro. - Abombamiento de aurícula derecha de 9.5 mm Aorta torácica de calibre normal, cambios ateromatosos. Superficies pleurales y pericardio sin alteraciones. Árbol traqueo-bronquial principal permeable. Pulmones adecuadamente insuflados, sin imágenes de condensación ni nódulos. No se observan linfonodos mediastínicos aumentados de tamaño. Esqueleto torácico sin lesiones. Suturas metálicas esternales.
IMPRESIÓN DIAGNÓSTICA: Tromboembolismo pulmonar agudo extenso con signos de sobrecarga derecha No se observan signos de infarto pulmonar